Tomografía computada de tórax
Hallazgos: Línea venosa subclavia izquierda con extremo distal en vena innominada Árbol tráqueo-bronquial principal permeable. Grandes vasos mediastínicos de trayecto y calibre normal. Pulmones bien insuflados, sin sombras de condensación ni nódulos. Pequeñas imágenes de enfisema paraseptal apical izquierdo. No se observa derrame pleural. No se observa linfonodos mediastínicos aumentados de tamaño. Corazón de tamaño normal.
Impresión: Enfisema pulmonar.